TC de tórax

Descripción de hallazgos:
Arbol traqueo-bronquial principal permeable. Extenso enfisema centrolobulillar y paraseptal, y quistes pulmonares de predominio central en ambos lóbulos superiores, asociado a opacidades en vidrio esmerilado. Tenues opacidades en los segmentos posteriores del lóbulo inferior derecho, que podrían estar asociados a hipoinsuflación. Bandas atelectásicas subsegmentarias de aspecto cicatricial en la base pulmonar izquierda. Derrame pleural de leve cuantía izquierdo, con realce pleural lineal y un tabique. No se observan linfonodos mediastínicos aumentados de tamaño. Corazón levemente aumentado de tamaño. Derrame pericárdico de moderada cuantía. Grandes vasos mediastínicos de trayecto y calibre normales. Cambios degenerativos de columna dorsal. Lesión focal hepática en el segmento VIII que realza con contraste, inespecífico. Quiste renal derecho.

Impresión diagnóstica:
Extenso enfisema pulmonar asociado a opacidad en vidrio esmerilado que probablemente representa neumonia descamativa. Derrame pleural izquierdo con signos de organizacion bandas atelectásicas basales ipsilaterales. Cardiomegalia y derrame pericárdico. Lesión focal hepática indeterminada